Tomografía computada de tórax
Descripción de hallazgos: Se observan densidades centrolobulillares en “árbol en brote” en el vértice del lóbulo superior derecho donde se observan además algunas bandas parenquimatosas densas y algunos nódulos calcificados. El nódulo de mayor tamaño mide 9 mm y sus contornos se observan parcialmente mal definidos. No se observan alteraciones significativas en el resto de los campos pulmonares. El árbol traqueobronquial principal se observa permeable. Bronquiectasias cilíndricas en relación a las bandas parenquimatosas descritas en el lóbulo superior derecho. Grandes vasos mediastínicos sin alteraciones, sólo algunas placas calcificadas en las paredes aórticas. No se observan linfonodos mediastínicos aumentados de tamaño. Calcificaciones en arterias coronarias. Cámaras cardiacas de tamaño normal. No se observa derrame pleural.
Impresión diagnóstica: Las alteraciones descritas son altamente sugerentes de TBC activa.